TC de tórax

Hallazgos:
Arbol traqueobronquial principal permeable. Grandes vasos mediastínicos de trayecto habitual, con leve elongación del tronco arterial braquiocefálico. Placa de ateromas calcificadas parietales aorticas. Pulmones adecuadamente insuflados. No se observa focos de condensación. No se observa derrame pleural ni neumotórax. No se identifica linfonodos mediastínicos aumentados de tamaño. Esófago aumentado de calibre, con contenido líquido-aéreo y signos de esófago-entero anastomosis en su porcion distal. Corazón de tamaño normal.

Impresión:
Examen sin evidencias de compromiso pulmonar secundario. Ateromatosis cálcica aórtica.